TOMOGRAFÍA COMPUTADA DE TÓRAX

DESCRIPCIÓN DE HALLAZGOS:
Árbol traqueo-bronquial principal permeable. Pulmones sin nódulos sospechosos. Pequeño nódulo calcificado benigno apical izquierdo. Focos de condensación y de opacidades en vidrio esmerilado parcheados, con engrosamiento septal en patrón en empedrado, de distribución predominantemente periférica, asociados a bandas subpleurales de predominio bibasal. Superficies pleurales y pericardio sin alteraciones. Corazón de tamaño normal. Calcificación de arterias coronarias. Grandes vasos mediastínicos de trayecto y calibre normales. Calcificaciones parietales aórticas y de vasos supraaórticos. No se observan linfonodos mediastínicos ni axilares aumentados de tamaño. Linfonodos hiliares calcificados. Esqueleto torácico sin lesiones infiltrativas ni traumáticas. Calcificación del ligamento longitudinal anterior de al menos 5 cuerpos vertebrales dorsales contiguos.

IMPRESIÓN:
Hallazgos tomográficos altamente sugerentes de neumonía por COVID-19. Ateromatosis aortocoronaria y de vasos supraaórticos. Hiperostosis esquelética idiopática difusa.